Tomografía computada de tórax
Descripción de hallazgos: Examen técnicamente adecuado, con buena opacificación de la arteria pulmonar y sus ramas. No se observan defectos de llene en el árbol arterial pulmonar compatibles con trombos. Tronco de la arteria pulmonar de 23 mm de diámetro. Cámaras cardiacas de tamaño conservado, con relación VD/VI < 1. Leve derrame pericárdico. Grandes vasos mediastínicos sin alteraciones. Adenopatías paratraqueales inferiores bilaterales de hasta 11 mm. No identifico derrame pleural. Árbol traqueo-bronquial principal permeable. Focos de condensación en ambas bases pulmonares, de predominio derecho y de distribución periférica. Nódulo pulmonar, poligonal de 10 mm bien definido, en el plano cisural a derecha, con las características de un linfáticos intrapulmonar. No se identifican otros nódulos sospechosos mayores de 5 mm. Esqueleto torácico sin lesiones de aspecto agresivo. En las porciones visibles del abdomen se identifica aumento de tamaño del bazo, mide 145 mm en el plano axial.
Impresión: Examen sin evidencias de tromboembolismo pulmonar. Focos de condensación bibasales de aspecto inflamatorio infeccioso. Hallazgos no sugerentes de neumonía COVID 19. Leve derrame pericárdico. Adenopatías mediastínicas, inespecíficas. Nódulo pulmonar derecho, que impresiona corresponder a un linfático intrapulmonar. Esplenomegalia, inespecífica.